Hallazgos:
Tráquea y bronquios permeables. Extensos focos de condensación en los segmentos basales de los lóbulos inferiores, mayor en el lóbulo inferior izquierdo, con dilatación bronquial asociada. No se observan evidentes signos de necrosis en este estudio sin uso de contraste. Las condensaciones mencionadas tienen cierto grado de organización con retracción, agrupación de estructuras broncovasculares y bandas atelectásicas gruesas. Se asocian a numerosos opacidades nodulares y peribronquiales en el lóbulo inferior izquierdo. Derrame pleural marginal derecho. Persisten pequeñas engrosamientos pleurales derechos calcificados descritos en estudio anterior. Pericardio sin alteraciones. Aorta torácica y arteria pulmonar de calibre conservado. Placas de edad calcio la pared aórtica. Corazón de tamaño normal. No se observan adenopatías hiliares o mediastínicas. Linfonodos cervicales inferiores axilares normales. Estructura ósea sin lesiones destructivas o infiltrativas. Colelitiasis como hallazgo incidental.

Impresión:
Examen sin hallazgos sugerentes de enfermedad neoplásica en el tórax. Focos de condensación pulmonar basales bilaterales mayor a izquierda, posiblemente origen infeccioso. Derrame pleural marginal derecho. Pequeñas placas pleurales, posiblemente relacionadas con exposición al asbesto. Aterosclerosis aórtica.